Hallazgos: Los nódulos pulmonares en control no han variado de tamaño. El mayor en el segmento lateral del lóbulo medio de aproximadamente 4 mm. La densidad lineal aspecto residual en el lóbulo inferior izquierdo. Tráquea y bronquios principales permeables. Estructuras vasculares mediastínicas de trayecto y calibre normales. Escasas placas calcificadas en vasos supraaórticos. No se observa linfonodos mediastínicos aumentados de tamaño. Osteopenia difusa. Acentuación de la cifosis dorsal. Pequeñas hernias diafragmáticas posteriores, con contenido adiposo, sin signos de complicación Aplastamiento de las plataformas superiores de los cuerpos vertebrales D12 y L1
Impresión: Pequeños nódulos pulmonares estables en tamaño. Aplastamiento de las plataformas superiores de los cuerpos vertebrales D12 y L1.